TC de tórax
Hallazgos: Árbol traqueobronquial principal permeable. Contraste oral en esófago torácico, sin salida del medio contraste hacia el mediastino. Disminución significativa en densidad de las opacidades en vidrio esmerilado y de los focos de condensación bilaterales presentes estudio previo, persistiendo algunas bandas parenquimatosas en lóbulos inferiores. Similar compromiso atelectásico de lóbulos inferiores. Derrame pleural bilateral leve a derecha y moderado a izquierda, sin variación significativa. Dilatación de la aorta ascendente sin cambios. Corazón de tamaño conservado, con adecuada relación de las cámaras ventriculares. Pericardio fino, sin derrame. Tronco de la arteria pulmonar de calibre normal. Persiste sin cambios el trombo para el segmento anterior del lóbulo superior derecho. Vías venosas centrales yugular pierda y subclavia derecha con extremos distales en vena cava superior
Impresión: Disminución significativa en densidad de las opacidades pulmonares bilaterales. Derrame pleural bilateral de similar cuantía. Persiste sin cambios el trombo para el segmento anterior del lóbulo superior derecho. No se han agregado signos tomográficos de sobrecarga ventricular derecha. Resto del estudio sin nuevos hallazgos.